Tomografía computada de tórax
Antecedentes: Neoplasia de colon. Control. Comparación: Tomografía del 3 de mayo de 2019.
Hallazgos: Tráquea y bronquios permeables. Parénquima sin focos de condensación ni nódulos sospechosos. Pleura normal. Aorta torácica de trayecto y calibre conservado. Arteria pulmonar de calibre normal. Corazón normal. Linfonodos mediastínicos e hiliares normales. Esófago sin alteraciones. Estructura ósea sin hallazgos significativos. Pared torácica sin hallazgos.
Impresión: Examen sin hallazgos sugerentes de diseminación en el tórax.